Informe de TC de tórax

Descripción de hallazgos:
Examen limitado por abundantes artefactos de movimiento respiratorio. Buena opacificación de la arteria pulmonar y sus ramas. No se observan defectos de llene en el árbol arterial pulmonar compatibles con trombos. Tronco de la arteria pulmonar de 22 mm de diámetro. Cámaras cardiacas de tamaño conservado, con relación VD/VI < 1. Grandes vasos mediastínicos sin alteraciones. Ateromatosis cálcica aortocoronaria y de ramas supraórticas Adenopatías cervicales inferiores, retrotraqueales, paratraqueales inferiores, subcarinales, hiliar derecha y paraesofágica de hasta 20 mm, de mayor tamaño que en estudio previo. Engrosamiento pleural irregular derecho, de realce heterogéneo, con loculos apical e inferior de leve mayor cuantía respecto a examen previo. Moderado derrame pleural izquierdo con algunos signos de loculacion, de mayor cuantia respecto a examen previo, asociado a atelectasia pasiva. No se evidencian engrosamiento pleurales. Disminución de volumen del pulmonía derecho con material de pleurodesis en su periferia, con atelectasias parciales pasivas del lóbulo inferior y medio. Esqueleto torácico sin lesiones agresivas. Fracturas antiguas costales inferiores derechas.

Impresión:
Examen sin evidencias de tromboembolismo pulmonar. Derrame pleural bilateral con signos de loculación, de mayor cuantía respecto a examen previo, asociado a atelectasia pasiva a izquierda. Cambios posquirúrgicos asociados a pleurodesis de pulmón derecho. Adenopatías mediastínicas e hiliares de mayor tamaño que en examen previo.